Tomografía computada de tórax
Descripción de hallazgos: Examen técnicamente adecuado, con buena opacificación de la arteria pulmonar y de sus ramas principales. No identifico defectos de llene en ramas de la arteria pulmonar compatibles con trombos. Tronco de la arteria pulmonar de calibre normal, mide 26 mm. Aumento de tamaño de las cámaras cardíacas, con signos de dilatación de ventricular derecha, sin cambios. Tráquea y bronquios principales permeables. Cambios postquirúrgicos de lobectomía superior izquierda. Pulmones poco insuflados. Se han agregado pequeños focos nodulares de relleno alveolar y opacidades en vidrio esmerilado en el segmento superior del lóbulo inferior izquierdo. El nódulo en vidrio esmerilado de 15 mm del segmento posterior del lóbulo superior derecho (imagen 93) presenta similar tamaño y características que en el estudio anterior Los nódulos sólidos de 4 mm de los segmentos apical (imagen 27) y del segmento posterior del lóbulo superior derecho (imagen 114), no muestran cambios de tamaño. Las restantes opacidades en vidrio esmerilado y la lesión quística multiloculada del segmento anterior del lóbulo superior derecho, permanecen estables. Trazas de enfisema centrolobulillar. Superficies pleurales sin alteraciones. Pericardio fino, sin derrame. Placas de ateroma calcificadas y no calcificadas en arterias coronarias, aorta y vasos supraórticos. Linfonodos mediastínicos de tamaño normal. Esqueleto torácico sin lesiones infiltrativas. Mastectomía izquierda. Clips en mama derecha.
Impresión: Estudio sin evidencia de tromboembolismo pulmonar. Han aparecido focos nodulares de relleno alveolar y en vidrio esmerilado en el lóbulo inferior izquierdo, que impresionan de origen inflamatorio infeccioso. Nódulo subsólido del lóbulo superior derecho y nódulos sólidos, sin cambios. El resto de las opacidades en vidrio esmerilado tampoco presentan variaciones significativas. Enfisema pulmonar. Ateromatosis aortocoronaria y de vasos supraaórticos.